Hallazgos:
Árbol tráqueo-bronquial principal permeable. Grandes vasos mediastínicos de trayecto y calibre normal. Calcificaciones parietales de la aorta ascendente y descendente. Pulmones bien insuflados, sin imágenes de condensación ni nódulos. Areas de enfisema centrolobular en ambos ápices pulmonares. No se observa derrame pleural. Corazón de tamaño normal.

Impresión:
Enfisema centrolobular.leve